TC de tórax

Descripción de hallazgos:
Traquea y bronquios principales permeables y de calibre normal. Enfisema paraseptal en las regiones superiores con bulas de hasta 2 cm. de diámetro. Leve condensación subpleural basal posterior y bandas lineales de aspecto atelectásico. No se observa derrame pleural. Grandes vasos de configuración y calibre conservado. Corazón de tamaño normal. No se observa linfonodos hiliares o mediastínicos aumentados de tamaño. Vía venosa con extremo en vena innominada. Osteopenia difusa y pérdida del trabeculado óseo normal secundario a mieloma. Disminución de altura de cuerpo vertebral dorsal medio en su plataforma superior compatible con un aplastamiento.

Impresión:
Leve condensación subpleural y bandas atelectásicas basales posteriores. Osteopenia difusa en el contexto de mieloma múltiple con signos de aplastamiento parcial de cuerpo vertebral dorsal medio.